Hallazgos: Vía aérea principal permeable, con leve engrosamiento parietal difuso. No se observa focos de condensación ni nódulos pulmonares de carácter sospechoso. Banda atelectásica en el segmento anterior del lóbulo superior izquierdo. Enfisema paraseptal, con bula apical derecha de 16 mm. Grandes vasos del mediastino de calibre normal. Escasas placas de ateroma calcificadas parietales aórticas. Corazón de tamaño normal, no se observa derrame pericárdico. Muy pequeña hernia hiatal por deslizamiento. Superficie pleural sin derrame, lisa. Sin lesiones óseas de carácter destructivo. Calcificaciones mamarias bilaterales. Aerobilia. Nódulo hipodenso exofítico cortical renal derecho de aspecto quístico de 43 mm.
Impresión: Leve enfisema pulmonar. Ateromatosis aórtica.